Hallazgos: Árbol traqueo bronquial principal permeable. En el parénquima pulmonar se advierte un leve enfisema de predominio paraseptal y en lóbulos superiores. No observo nódulos ni masas pulmonares. A nivel de mediastino no se advierte presencia de tejido tímico. Hay linfonodos calcificados a nivel del hilio pulmonar derecho, probablemente residuales. La aorta y la arteria pulmonar son de calibre normal. Corazón de tamaño normal. No hay alteraciones pericárdicas.
Impresión: No se observa evidencia de hiperplasia tímica ni timoma en este estudio. Leve enfisema pulmonar.